INFORME DE TC DE TÓRAX
HALLAZGOS: Arbol tráqueo bronquial principal permeable. Secreciones en el tercio medio de la tráquea. Canula de traqueostomía a 50 mm. de la carina. Se ha resuelto en el foco de condensación basal izquierdo presente en el examen anterior, persistiendo una pequeña banda atelectásica basal. No se observan focos de condensación. Bandas atelectásicas en base derecha de aspecto cicatricial. Opacidades en vidrio esmerilado, parchadas, ubicadas en el lóbulo inferior derecho y en el aspecto más caudal del segmento posterior del lóbulo superior derecho. Corazón de tamaño normal. Grandes vasos mediastínicos de calibre conservado. Placas ateromatosas cálcicas marginales de aorta y tronco supraaórticos. Algunas calcificaciones coronarias. No se observan linfonodos mediastínicos aumentados de tamaño. No se evidencia derrame pleural ni pericárdico. Elementos de artrodesis de columna cervical con osteolisis irregular de cuerpos vertebrales cervicales inferiores ya visualizado en examen anterior.
IMPRESIÓN: Opacidades en vidrio esmerilado en el lóbulo derecho, inespecíficas que pueden estar en contexto inflamatorio o infeccioso. Bandas atelectásicas cicatriciales bibasales mayores a derecha. Resolución del foco de condensación basal izquierdo. Ateromatosis aórtica y coronaria.